Informe de TC de tórax
Hallazgos: Árbol traqueo-bronquial principal permeable. Pulmones sin imágenes de condensación. Han regresado las opacidades nodulares pulmonares bilaterales con halo en vidrio esmerilado, descritas en el estudio previo. Persisten algunos nódulos de hasta 4 mm periféricos en los lóbulos superiores. Dos nódulos subpleurales de 3 mm en el lóbulo inferior derecho, inespecíficos. Pequeños nódulos endobronquiales poco definidos de hasta 4 mm en el lóbulo inferior izquierdo, especialmente en el segmento basal posterior, no evidentes en examen previo. Nódulo poligonal en el segmento basal anteromedial del lóbulo inferior izquierdo de 5 mm, sin cambios. Superficies pleurales y pericardio sin alteraciones. Corazón de tamaño normal. No se observan adenopatías mediastínicas ni hiliares. Regresión de las adenopatías cervicales inferiores derechas. Regresión significativa de la masa de partes blandas en la región axilar y cervical inferior derecha, visible en estudio previo, persistiendo una pequeña adenopatía axilar derecha de 15 mm. Otros pequeños linfonodos axilares derechos de hasta 7 mm. Lesiones osteolíticas y escleróticas en los arcos costales 4º, 5° y 6° derechos y 4° arco costal izquierdo, sin cambios significativos. Trayecto hipodenso en el plano subcutáneo de la región axilar derecha. Pequeña hernia hiatal por deslizamiento.
Impresión diagnóstica: Regresión significativa de la masa axilar y cervical derecha y de las adenopatías regionales. Regresión de las opacidades nodulares pulmonares bilaterales. Algunos nódulos pulmonares bilaterales, de naturaleza indeterminada. Lesiones mixtas en arcos costales, sin cambios. Pequeña hernia hiatal.